Tomografía computada de tórax
Hallazgos: Árbol tráqueo-bronquial principal permeable, con engrosamiento parietal difuso. Bronquiectasias cilíndricas leves en segmento anterior del LSD, LM y segmento superior del LID, éstas últimas con contenido mucoso impactado y una calcificación de 4 mm en su interior. No se observa imágenes de condensación. Nódulo sólido periférico de 5 mm en el lóbulo medio (IM 77). Superficies pleurales y pericardio sin alteraciones. No se observa derrame pleural. Grandes vasos mediastínicos de trayecto y calibre normal. Corazón de tamaño normal. Calcificaciones en el plano valvular aortico y coronarias. Linfonodos aumentados de tamaño a nivel paracardiaco derecho, cadena mamaria interna, prevasculares y para aórticos, de hasta 11 mm. Linfonodos calcificados en hilio derecho. Esqueleto torácico sin lesiones destructivas. Moderada cantidad de líquido perihepático, periesplénico y en ligamento gastroesplénico.
Impresión: Adenopatías mediastínicas. Bronquiectasias leves derechas asociado a impactación mucosa de bronquiectasia en el LID. (broncocele). Pequeño nódulo pulmonar derecho, de origen indeterminado.